DESCRIPCIÓN DE HALLAZGOS: Árbol traqueo bronquial permeable. Pulmones de volumen y arquitectura normal, sin opacidades patológicas. Superficies pleurales normales, no hay derrame pleural. Pericardio fino, sin derrame ni calcificaciones. Imagen del timo de aspecto normal para la edad. No hay adenopatías mediastínicas. En la estructura ósea no se demuestra lesiones.
IMPRESIÓN: Sin hallazgos de significado patológico.